Hallazgos: Adecuada opacificación del tronco de la arteria pulmonar que mide 29 mm de diámetro. Las ramas principales no presentan defectos de llenado. Defectos de llenado de las ramas segmentarias basal anterior posterior y lateral derechas. También del segmento lingular inferior y basal anteromedial del LII. Aorta ascendente de 32 mm. Aorta descendente de 25 mm. Troncos supraaórticos permeables y de calibre conservado. Pequeño foco de condensación pulmonar periférico en el segmento anteromedial basal izquierdo, de bordes convexos. También en el segmento basal anterior derecho se observa un foco de condensación pequeño. No se observan signos de neumotórax ni derrame pleural. No hay adenopatías mediastínicas. Corazón de tamaño normal con VD/VI menor de 1
Impresión: Tromboembolismo pulmonar segmentario basal anterior posterior y lateral derecho, lingular inferior y basal antero medial izquierdo, asociado a pequeños focos de condensación periféricos pueden corresponder a zonas de infarto pulmonar.